TC de tórax
Hallazgos: Nódulo de 3 mm en el segmento basal lateral del lóbulo inferior derecho. Nódulo de 4 mm en el segmento superior del lóbulo inferior derecho. Nódulo de 3 mm en el segmento apicoposterior del lóbulo superior izquierdo. Nódulo de 3 mm en el segmento singular superior del lóbulo superior izquierdo. Bandas atelectásicas en ambos lóbulos inferiores, lóbulo medio y língula. No se observa derrame pleural ni neumotórax. Silueta cardiaca de tamaño normal. Grandes vasos mediastínicos sin alteraciones. Linfonodos mediastínicos paracardíacos derechos, discretamente aumentados de tamaño, el mayor mide 16 mm,
Impresión: Adenopatías paracardíacas.